Hallazgos: Árbol traqueo bronquial principal permeable. Engrosamiento parietal difuso del árbol bronquial, de predominio en lóbulos inferiores, que compromete los bronquios principales, lobares y segmentarios, hallazgo más notorio en la base pulmonar derecha. Fenómenos de impactación mucosa de la vía aérea distal a derecha. Imágenes nodulares centrolobulillares mal definidas, mayores a derecha, algunas con distribución en árbol en brote, principalmente en el segmento posterior del lóbulo superior y en el segmento superior del lóbulo inferior a derecha. No se observan focos de condensación ni nódulos de aspecto sospechoso. No se identifica derrame pleural ni pericárdico. Vasos mediastínicos de calibre normal. No se observan linfonodos mediastínicos aumentados de tamaño. Linfonodos hiliares derecha de hasta 10 mm de diámetro menor. Imagen nodular hipodensa tiroidea en el istmo, de 3 mm.
Impresión diagnóstica: Signos inflamatorios bronquiales, mayor a derecha, posiblemente de origen infeccioso. Adenopatías hiliares derechas, inespecíficas.